Tomografía computada de tórax
Hallazgos: Vía aérea principal permeable. Discreto engrosamiento de las paredes bronquiales bilateral. No se observan focos de condensación. Fina banda atelectásica lingular. No se observa derrame pleural ni neumotórax. Corazón aumentado de tamaño. No se observa derrame pericárdico. Suturas metálicas en aorta ascendente y arteria pulmonar. Calcificaciones parietales aórticas.Stent en arteria descendente anterior. Linfonodos mediastínicos menores de 10 mm. Material lineal denso en venas subclavia y braquiocefálica izquierdas. Línea y alambres de cerclaje esternales continuos. Incurvación escoliótica de columna dorsal alta de convexidad derecha. Electrodos epicárdicos.
Impresión: Examen sin hallazgos significativos.